Tomografía computada de tórax
Hallazgos: Tráquea y bronquios principales permeables. Numerosos nódulos pulmonares bilaterales bien delimitados, de distintos tamaños distribuidos al azar en ambos campos pulmonares compatibles con implantes secundarios, los de mayor tamaño corresponden a un nódulo de 8 mm en el segmento ápico-posterior del lóbulo superior izquierdo y dos nódulos de 7 mm cada uno paracisurales en este mismo segmento. Hay derrame pleural derecho leve. Finas atelectasias subsegmentarias bibasales. Aorta torácica elongada tortuosa y con calcificación parietal. Tronco de la arteria pulmonar dilatado (3,6 cm), sin defectos de llene en sus ramas intrapulmonares hasta el nivel segmentario. Corazón globalmente aumentado de tamaño. No hay derrame pericárdico. No hay adenopatías mediastínicas. Tiroides aumentada de tamaño de aspecto nodular.
Impresión: Múltiples nódulos pulmonares compatibles con implantes secundarios. Bocio nodular. Derrame pleural derecho. Cardiomegalia, signos de hipertensión pulmonar. Ateromatosis cálcica de la aorta abdominal.